TC de tórax

Hallazgos:
Examen limitado por artefacto de movimiento. En estas condiciones: Vía aérea principal permeable. Dilatación y engrosamiento bronquial difuso bilateral, con múltiples imágenes de impactación mucosa, asociado a opacidades nodulares centrolobulillares y en vidrio esmerilado que predominan en el aspecto posterior de los segmentos superiores y basales de ambos lóbulos inferiores, algunas de éstas parcialmente confluentes. Foco de condensación en el segmento lateral del lóbulo medio, de menor tamaño que en estudio previo. Persiste sin variaciones significativas la pequeña condensación basal posterior derecha periférica. Atelectasias subsegmentarias bibasales. No se identifican nódulos pulmonares sospechosos. No se observa derrame pleural ni pericárdico. Corazón de tamaño normal. Grandes vasos mediastínicos de calibre conservado. Adenopatías hiliares bilaterales, posiblemente reactivas. No se observan linfonodos mediastínicos aumentado de tamaño. No se identifican lesiones óseas de aspecto agresivo. Contenido gástrico espontáneamente denso.

Impresión:
Opacidades parenquimatosas de predominio en el aspecto posterior de ambos lóbulos inferiores, asociadas a dilatación y engrosamiento bronquial, posiblemente en contexto inflamatorio infeccioso secundario a episodios de aspiración. Condensación en el segmento lateral del lóbulo medio, de menor tamaño que en estudio previo. Pequeña condensación periférica basal posterior derecha, sin variaciones significativas.